Informe de TC de tórax

Descripción de hallazgos:
Examen técnicamente adecuado, con buena opacificación de la arteria pulmonar y sus ramas. No se observan defectos de llene en el árbol arterial pulmonar compatibles con trombos. Tronco de la arteria pulmonar de 27 mm de diámetro. Cámaras cardiacas de tamaño conservado, con relación VD/VI < 1. Calcificación de arterias coronarias. No se identifica derrame pericárdico. Grandes vasos mediastínicos de trayecto y calibre normal. Ateromatosis aórtica parcialmente calcificada. Leve derrame pleural derecho. No se identifica derrame pleural izquierdo ni neumotórax. Árbol traqueo-bronquial principal permeable. Masa pulmonar central con epicentro en el lóbulo medio y extensión al lóbulo superior derecho, mide aproximadamente 92 x 60 mm en sus diámetros mayores. Hacia lateral la masa contacta ampliamente la superficie pleural parietal y de la cisura menor, con borramiento del tejido adiposo extrapleural y hacia medial invade el hilio y el mediastino en la región paratraqueal inferior derecha y subcarinal, estenosando el bronquio principal derecho y amputando el bronquio y los vasos de los lóbulos superior derecho y medio. Cruza la línea media hasta contactar el aspecto posterior de la aorta ascendente, el bronquio principal y la arteria pulmonar izquierdas. La masa también determina disminución de calibre del bronquio lobar inferior derecho, de la vena cava superior y compresión de la aurícula derecha. Se asocia a múltiples pequeños nódulos satélite. Conglomerado nodular sólido de aproximadamente 25 mm en el segmento apical del LSD y un nódulo sólido de 6 mm en el segmento posterior del LSD (imagen 155). Engrosamiento septal liso difuso del pulmón derecho, mayor en lóbulo medio y lóbulo superior y tenue vidrio esmerilado difuso de algunas imágenes de engrosamiento septal en el pulmón izquierdo. Adenopatías subaórticas de hasta 15 mm. Imágenes quísticas aéreas subpleurales en el segmento basal posterior del lóbulo inferior derecho, inespecíficas. Esqueleto torácico sin lesiones traumáticas ni infiltrativas evidentes.

Impresión diagnóstica:
Examen sin evidencias de tromboembolismo pulmonar. Masa pulmonar central derecho de aspecto neoplásico, con extensión hiliar y mediastínica, según lo descrito y nódulos pulmonares satélite. Engrosamiento septal derecho que puede corresponder a edema o linfangitis carcinomatosa. Leve derrame pleural derecho. Adenopatías subaórticas. Ateromatosis aortocoronaria.